TC de tórax
Hallazgos: Tráquea y árbol bronquial principal permeable. No se observan focos de condensación. Disminución de volumen de lóbulo inferior izquierdo. Aumento de tamaño de nódulos pulmonares en el lóbulo inferior izquierdo, uno de ellos adyacente a la superficie diafragmática aumento de 12 a 20 mm (imagen 285). Otro de 7 mm la región medial, mide 9 (imagen 277). El nódulo posterior persiste de 19 mm de diámetro mayor, sin embargo con aumento de su diámetro de la región inferior. Ha disminuido de tamaño la opacidad nodular sólida ubicada en el segmento basal anteromedial del lóbulo inferior izquierdo, que antes medía 14 mm, midiendo actualmente 12 mm (imagen 271). Restantes nódulos pulmonares bilaterales pequeños no han variado en número ni tamaño. Enfisema pulmonar centrolobulillar leve y paraseptal sustancial, sin cambios. Persistencia de las bandas parenquimatosas atelectásicas en lóbulos inferiores. Corazón y grandes vasos sin cambios. Arterias bronquiales dilatadas hasta 3 mm. Se ha hecho evidente una adenopatía periesofágica de 11 mm (imagen 184) y una adenopatía hiliar izquierda de 10 mm adyacente a la vena pulmonar inferior (imagen 195). El resto de las adenopatías presentan un leve mayor diámetro con variaciones no mayores de 1 mm. Ha aparecido un leve derrame pleural izquierdo. Hernia hiatal por deslizamiento con contenido adiposo. No se identifica lesiones óseas de aspecto agresivo. Fracturas costales del cuarto al sexto arcos costales anteriores izquierdos, con signos de consolidación. Reservorio de quimioterapia en región pectoral izquierda, con extremo distal de catéter en vena innominada.
Impresión diagnóstica: Aumento de tamaño de los nódulos pulmonares del lóbulo inferior izquierdo. Aumento de tamaño de adenopatía mediastínica e hiliar izquierda. Leve derrame pleural izquierdo que no estaba presente en estudio anterior.